TC de tórax
Descripción de hallazgos: Árbol traqueo-bronquial principal permeable. Pulmones adecuadamente insuflados, sin imágenes de condensación ni nódulos sospechosos. Superficies pleurales y pericardio sin alteraciones. No se observa derrame pleural. Corazón de tamaño normal. Aorta y arteria pulmonar de calibre normal. No se aprecian adenopatías mediastínicas. Lesión expansiva, de aspecto agresivo, centrada en el décimo arco costal anterior izquierdo. Presenta una masa de de partes de 52 x 84 x 58 mm en sus diámetros principales, produce osteolisis e infiltra los músculos intercostales, transvero abdominal y oblicuo interno, desplazando el músculo oblicuo externo, e invade la cavidad abdominal desplazando el colon izquierdo, sin evidente invasión.
Impresión diagnóstica: Lesión de la décima costilla izquierda, de aspecto agresivo. En el diagnóstico diferencial considerar condrosarcoma.